TC DE TÓRAX
DESCRIPCIÓN DE HALLAZGOS: Arbol traqueobronquial principal permeable. Pulmones adecuadamente insuflados, sin imágenes sugerentes de condensación. Múltiples nódulos pulmonares bilaterales de distribución al azar, de mayor cuantía que en examen previo. Los de mayor tamaño están en el segmento lingular inferior de 11 mm (previo de 11 mm), paravertebral derecho de 10 mm (previo 8 mm) y lóbulo inferior derecho de 8 mm (previo 7 mm). Pericardio y superficies pleurales sin alteraciones. Corazón de tamaño normal. Grandes vasos mediastínicos de trayecto y calibre normal. No se observan linfonodos mediastínicos aumentados de tamaño. Esqueleto torácico sin alteraciones.
IMPRESIÓN: Control de neoplasia tiroídea. Persistencia de nódulos pulmonares bilaterales con leve aumento de tamaño y número.